TOMOGRAFÍA COMPUTADA DE TÓRAX
DESCRIPCIÓN DE HALLAZGOS: Árbol traqueo-bronquial principal permeable. Se mantiene estable el nódulo subpleural del segmento superior del LII (imagen 117). No han aparecido nódulos sospechosos. No se observan focos de condensación, derrame pleural ni neumotórax. Corazón de tamaño normal, sin derrame pericárdico. Dilatación de tronco de la arteria pulmonar, mide 32 mm. Ateromatosis cálcica del arco aórtico, vasos supraaórticos y aorta descendente. Origen del tronco de la arteria bronquial a partir de la subclavia izquierda como variante, con aneurisma, sin cambios significativos respecto a estudio previo. Leve dilatación de arterias bronquiales. No se observan lesiones óseas de aspecto agresivo. Reservorio de quimioterapia en región pectoral derecha, con extremo distal del catéter en vena cava superior. Pequeña hernia hiatal.
IMPRESIÓN DIAGNÓSTICA: Estudio sin evidencia de diseminación torácica. Pequeño nódulo del LII, estable. Dilatación de la arteria pulmonar y arterias bronquiales. Aneurisma del tronco arterial bronquial, sin cambios. Ateromatosis aórtica y de vasos supraaórticos.